Descripción de hallazgos: Adecuada opacificación de la arteria pulmonar. El tronco de la arteria pulmonar es de calibre normal, 2.7 cm. Defecto de llene a nivel de la bifurcación de la arteria principal izquierda, con obstrucción completa de la rama interlobar, lingular y segmentarias basales. A derecha existe defecto de llene parcial a nivel de la arteria interlobar proximal a la bifurcación para las ramas basales, las que también se encuentran con defecto de llene. Corazón aumentado de tamaño. La relación VD/VI es mayor a 1. Extensa calcificación del anillo de la válvula mitral. Gran hernia hiatal ya vista en exámenes previos. Tubo oro traqueal en posición adecuada. Tráquea y bronquios principales permeables. Extensas opacidades de retículo intralobulillar asociado a bronquiectasias y bronquiolectasias por tracción, de distribución preferentemente periférica, asociados a áreas de aumento de la atenuación en vidrio esmerilado sin cambios con respecto a examen previo. No se demuestra derrame pleural.
Impresión diagnóstica: TEP bilateral. Signos de sobrecarga ventricular derecha. Enfermedad pulmonar difusa, con elementos de fibrosis. Gran hernia hiatal.